Hallazgos:
Árbol traqueo bronquial principal permeable. Bandas atelectásicas en ambos lóbulos inferiores, lóbulo medio y língula. Pequeña formación quística con contenido aéreo en el lóbulo medio, de aproximadamente 1 cm de diámetro. No observo nódulos pulmonares. Estructuras vasculares mediastínicas sin alteraciones. No se observa linfondos mediastinicos aumentados de tamaño. Cámaras cardíacas de tamaño normal. No observo derrame pleural.